TC de tórax
Descripción de hallazgos: Árbol traqueo-bronquial principal permeable. Engrosamiento de las paredes de la vía aérea. En los segmentos posteriores de los lóbulos superiores y en la periferia del lóbulo inferior derecho se identifica algunas densidades centrolobulillares confluentes y opacidades en vidrio esmerilado. También existen otros focos de opacidades alveolares adyacentes en lóbulo medio y língula. No se observan nódulos mayores de 4 mm. Superficies pleurales y pericardio sin alteraciones. Leve crecimiento de la aurícula izquierda. Ateromatosis coronaria calcificada. Grandes vasos mediastínicos de trayecto y calibre normales. Moderada ateromatosis aórtica calcificada. No se observan linfonodos mediastínicos aumentados de tamaño. Esqueleto torácico sin lesiones traumáticas ni infiltrativas evidentes.
Impresión: Opacidades en vidrio esmerilado y centrolobulillares pulmonares bilaterales de aspecto inflamatorio. Ateromatosis aortica y coronaria.